Tomografía computada de tórax
Hallazgos: Árbol tráqueo-bronquial principal permeable. Enfisema centrolubulillar bilateral. Lesión cavitada en segmento anterior del LSD de 12 mm, no presente en examen previo. Se identifican nódulos en siguientes segmentos: Ubicación Octubre 2012 Noviembre 2012 Apicoposterior LSI 3 6 Anterior LSI 3 7 Han aumentado las opacidades peribronquiales en el LSI al comparar con examen anterior. Se ha agregado un foco de ocupación del espacio aéreo basal izquierdo asociado a engrosamiento bronquial. No se observa derrame pleural Se identifica en el segmento posterior del LII un nódulo de base pleural, con área de vidrio esmerilado, que mide 16 mm No se observa linfonodos mediastínicos aumentados de tamaño. Grandes vasos mediastínicos de trayecto y calibre normal. Corazón de tamaño normal.
Impresión: Nódulos pulmonares de los cuales han aumentado de tamaño al comparar con examen previo. Lesión nodular cavitada en el LSD que no estaba presente en el examen anterior. Las opacidades de relleno alveolar y peribroncovaculares descritas pueden estar en el contexto de un compromiso inflamatorio-infeccioso o neoplásico secundario. Se sugiere controlar.